Hallazgos:
Árbol traqueo-bronquial principal permeable. Pulmones adecuadamente insuflados, sin nódulos sospechosos evidentes. Focos parcheados de opacidades condensantes y en vidrio esmerilado de distribución periférica, levemente retractiles, asociados a bandas subpleurales y patrón peri lobulillar como signos de organización, predominan en segmentos posteriores y basales. Superficies pleurales y pericardio sin alteraciones. Corazón de tamaño normal. Grandes vasos mediastínicos de trayecto y calibre normales. Placas de ateroma parcialmente calcificadas en el arco aórtico y vasos supraaórticos. No se observan linfonodos mediastínicos ni axilares aumentados de tamaño. Esqueleto torácico sin lesiones infiltrativas ni traumáticas. No se identifica alteraciones del esófago torácico, en especial no se observa hernia hiatal.

Impresión:
Hallazgos sugerentes de neumonía multifocal, en patrón reportado como típico de COVID-19. Ateromatosis aortica y de vasos supraaórticos.